Informe de TC de tórax
Hallazgos: Se logra adecuado contraste a nivel de arteria pulmonar y ramas segmentarias. No se observan defectos de llene sugerentes de trombos. Arteria pulmonar a nivel de la bifurcación de calibre normal. Cámaras cardiacas de tamaño normal, sin desviación de septo y con relación VD/VI menor a 1. Árbol tráqueo-bronquial principal permeable. Grandes vasos mediastínicos de trayecto y calibre normal. Ateromatosis cálcica aortica y coronaria. Cateter yugular doble lumen cuyo extremo distal se ubica en vena cava superior insinuado en auricula. Pulmones bien insuflados, sin imágenes de condensación. Algunas bandas atelectásicas bilaterales. Enfisema paraseptal de predominio en los lobulos superiores. Nódulo subpleural en segmento anterior del lóbulo superior de 4mm. Dos nódulos de 6mm y 4mm segmento lateral del lóbulo medio. No se observa derrame pleural. No se observa linfonodos mediastínicos aumentados de tamaño.
Impresión diagnóstica: Examen negativo para tromboembolismo pulmonar. Leve enfisema paraseptal. Nódulos de naturaleza indeterminada. Ateromatosis cálcica aórtica y coronaria.